TC de tórax

Descripción de hallazgos:
Examen técnicamente limitado por contextura de la paciente. Se obtiene contraste adecuado de la arteria pulmonar y sus ramas hasta nivel segmentario. Tronco de la arteria pulmonar pulmonar dilatado (44 mm). Pequeños defectos de llene lineales en ramas segmentarias del ambos lóbulos superiores e inferiores y en rama interlobar izquierda. Dilatación del VD (54 mm). Relación VD/VI mayor a 1. Tráquea y bronquios principales permeables. No se observa foco de condensación ni evidencia de derrame pleural. No se observa linfonodos mediastínicos aumentado de tamaño. Aorta de trayecto y calibre normales. Placas calcificadas en la paredes aórticas. Calcificaciones en arterias coronarias.

Impresión:
Defectos de llene lineales no oclusivos en ramas arteriales pulmonares. No es posible precisar si corresponder a trombos agudos o residuos de eventos embólicos previos. Dilatación de arteria pulmonar, lo que puede traducir hipertensión pulmonar. Dilatación del VD.